TC de tórax
Antecedentes clínicos: Enfermedad del tejido conectivo en tratamiento inmunosupresor, fiebre de origen desconocido.
Hallazgos: Examen limitado por adquisición en espiración. Vía aérea principal permeable. No se observa focos de condensación. Engrosamiento septal liso en los lóbulos inferiores. Atelectasias bibasales. No se observa derrame pleural. Grandes vasos mediastínicos permeables. Aumento de calibre del tronco arteria pulmonar, mide 35 mm. Corazón levemente aumentado de tamaño en forma global. Derrame pericárdico leve a moderado. Linfonodos mediastínicos paratraqueales superiores aumentado de tamaño hasta 12 mm. Linfonodos axilares cervicales inferiores bilaterales levemente aumentados de tamaño. Glándula tiroides levemente aumentada de tamaño, con nódulos hipodensos bilaterales. Esqueleto torácico sin lesiones traumáticas ni destructivas.
Impresión diagnóstica: Signos de edema pulmonar. Leve a moderado derrame pericárdico. Cardiomegalia. Dilatación de arteria pulmonar. Adenopatías axilares, cervicales inferiores y mediastínicas. Nódulos tiroideos.